Tomografía computada de tórax
Hallazgos: Artefacto de movimiento que dificulta el análisis de las imágenes. Contenido hipodenso de los bronquios para el LID y LM, asociado a condensación-atelectasia del LID y atelectasia del LM. Atelectasias subsegmentarias de LII. Derrame pleural bilateral, mínimo a derecha y leve a izquierda. Tubo traqueal con extremo distal a 45 mm de la carina. No se observan nódulos pulmonares. Superficies del pericardio sin alteraciones. Corazón de tamaño normal. Grandes vasos mediastínicos de trayecto y calibre normales. No se observan linfonodos mediastínicos aumentados de tamaño. Esqueleto torácico sin lesiones traumáticas ni infiltrativas evidentes. Sonda enteral avanzada a estómago. Catéter venoso central con extremo distal en vena cava superior. Artefacto metálico posterior a la cola pancreática.
Impresión diagnóstica: Condensación - atelectasia del LID y atelectasia del LM, asociado a contenido hipodenso endobronquial. Atelectasias subsegmentarias de LII, no visible en examen previo. Derrame pleural bilateral mayor a izquierda.